Tomografía computada de tórax

Antecedentes:
Anemia aplástica. Síndrome febril.

Descripción de hallazgos:
Árbol traqueo-bronquial principal permeable. No se observa imágenes de condensación. Atelectasias subsegmentarias en ambos segmentos posteriores de los lóbulos inferiores. Fino reticulo bibasal, posiblemente hipoinsuflatorio. Leve enfisema centrolobulillar. En el lóbulo superior derecho, se identifican 3 nódulos de morfología triangular de hasta 3 mm, con aspecto de linfonodos intrapulmonares. Dos nódulo sólidos de 7 mm ubicados en el segmento apical y anterior del lóbulo superior derecho (Imagen128 y 174 respectivamente). Nódulo sólido de 7 mm en el segmento apicoposterior del lóbulo superior izquierdo (Imagen 101). En el mismo segmento, se identifica 4 nódulos sólidos de hasta 5 mm (imagen 102). En el segmento superior del lóbulo inferior izquierdo se observa un nódulo sólido de 4 mm (Imagen 183) En el lóbulo superior izquierdo se identifica una cicatriz retráctil parcialmente calcificada, lo que se asocia a ganglios hiliares izquierdos y mediastínicos calcificados, de aspecto residual. Superficie pleural y pericardio sin alteraciones. Corazón de tamaño normal. Grandes vasos mediastínicos de calibre y trayecto conservados. Placa ateromatosa parietal aislada en origen de la arteria carótida común izquierda. Adenopatía subcarinal de hasta 10mm. Adenopatías del ligamento gastrohepático, y periesofágicas de hasta 13 mm. No se identifica otros linfonodos mediastínicos aumentados de tamaño. Secuela de fractura del octavo arco costal posterior izquierdo. No se observa lesiones óseas infiltrativas.

Impresión diagnóstica:
Nódulos pulmonares bilaterales, de naturaleza indeterminada. Adenopatias subcarinales, paraesofpagicas y del ligamento gastroheppático, inespecificas. Leve enfisema pulmonar. Secuelas de infección granulomatosa antigua en lóbulo superior izquierdo.